Hallazgos:
Árbol traqueo-bronquial principal permeable. Discreto aumento grosor de las paredes bronquiales. Pulmones adecuadamente insuflados, sin imágenes de condensación ni nódulos sospechosos. Pequeños nódulos de 3 mm en los segmentos superior del lóbulo inferior derecho y basal posterior del lóbulo inferior izquierdo (imágenes 149 y 186 respectivamente). Superficies pleurales y pericardio sin alteraciones. No se observa derrame pleural. Corazón de tamaño normal. Grandes vasos mediastínicos de trayecto y calibre normales. Leve ateromatosis aórtica. No se observan linfonodos mediastínicos ni hiliares aumentados de tamaño. Esqueleto torácico sin lesiones de aspecto agresivo. Espondilosis dorsal. Pequeño foco de enostosis en el cuerpo vertebral T8.

Impresión:
Leve ateromatosis aórtica. Espondilosis dorsal.